Informe de TC de tórax

Hallazgos:
Vía aérea principal permeable. Tubo traqueal con extremo distal a 29 mm de la carina. Atelectasia completa de ambos lóbulos inferiores. Persisten los múltiples nódulos pulmonares de centro con densidad líquida, de distribución predominantemente periférica, que no presentan variación en cuanto a su tamaño. El nódulo cavitado de segmento anterior del LSD presenta excavación de mayor tamaño y se extiende al tejido adiposo extrapleural, contactando el plano muscular intercostal profundo. Focos de condensación del lóbulo superior derecho de similar extensión, con leve menor densidad de los focos peribronquiales en el segmento apical. Derrame pleural bilateral de moderada cuantía, mayor que en el estudio previo, con densidad líquida y algunos contornos convexos a izquierda, compatible con loculación. Grandes vasos mediastínicos de trayecto normal. El tronco de la arteria pulmonar mide 39 mm. Corazón aumentado de tamaño, de forma global. Catéteres venosos centrales yugulares bilaterales, con extremos distales en vena cava superior. Sonda enteral con extremo distal en el fondo gástrico. Adenopatías paratraqueales inferiores derechas sin variacion en tamaño. Nódulos hipodensos tiroideos. Persisten signos de sinovitis glenohumeral derecha, han aumentado de tamaño algunas de las colecciones de los músculos pectorales, la mayor visible en este estudio mide 35 mm

Impresión:
Nódulos cavitados bilaterales, compatibles con embolias sépticas, en lóbulo superior derecho con inicial extensión a la pared torácica. Focos de condensación del lóbulo superior derecho de leve menor densidad. Derrame pleural bilateral moderado de mayor cuantía, con signos de loculación a izquierda. Aumento de las colecciones y de los signos de sinovitis glenohumeral derecha. Resto del estudio no presenta cambios significativos.